Tomografía computada de tórax
Hallazgos: Árbol traqueo-bronquial principal permeable. Leve neumotórax derecho con tubo de drenaje con extremo en espacio pleural adyacente al segmento apical del LSD. No se observa bulas ni quistes pulmonares. Leve derrame pleural derecho y laminar a izquierda. Opacidades en vidrio esmerilado en el aspecto posterior de los segmentos apical y posterior del LSD y, en menor medida, peribroncovasculares izquierdas, que pueden ser de origen inflamatorio o hemorrágico. Atelectasias subsegmentarias bibasales, mayor a derecha. Cisura accesoria derecha. Pequeños nódulos pulmonares bilaterales menores de 4 mm. No se observan linfonodos mediastínicos aumentados de tamaño. Corazón de tamaño normal. Pericardio sin alteraciones. Grandes vasos mediastínicos de calibre y trayecto normales. Esqueleto torácico sin lesiones destructivas. Leve enfisema de partes blandas en relación al sitio de inserción del tubo de drenaje.
Impresión diagnóstica: Leve hidroneumotórax derecho. Derrame pleural laminar izquierdo.